TC de tórax
Descripción de hallazgos: Se ha instalado endoprótesis desde el segmento distal del arco aórtico hasta el segmento proximal de la aorta torácica, sin identificar imágenes que sugieran endoleak ni colecciones protésicas. Estabilidad en la extensión torácica de la disección, que inicia distal al origen de la arteria subclavia y se extiende hacia la aorta abdominal. El lumen verdadero persiste permeable en toda su extensión torácica, con moderada compresión en segmento proximal. Lumen falso con trombosis en el segmento proximal de la aorta torácica y permeable hacia distal. Raíz y aorta ascendente de calibre normal, sin alteración parietal significativa. Troncos supraaórticos permeables, no comprometidos por el rasgo de disección. Leve derrame pleural bilateral, sin cambios. No se observa derrame pericárdico ni neumotórax. Corazón de tamaño normal. Árbol bronquial principal permeable. Disminución de densidad del foco en vidrio esmerilado del segmento apical de lóbulo superior derecho. No se observan linfonodos mediastínicos mayores a 10 mm. Resto del estudio sin cambios.
Impresión: Endoprótesis de aorta torácica sin signos de complicación actual. Estabilidad en la disección aórtica toracoabdominal, con endoprótesis de aorta torácica. Leve derrame pleural bilateral, sin variación significativa. Foco en vidrio esmerilado en segmento apical del LSD menor densidad.